Tomografía computada de tórax
Hallazgos: Traqueostomía, bien posicionada. Vía aérea principal permeable. Engrosamiento difuso de las paredes bronquiales. Enfisema pulmonar de predominio superior paraseptal. Atelectasia parcial del lóbulo inferior derecho y atelectasias en banda en el lóbulo inferior izquierdo. No se observa nódulos mayores de 4 mm. No se identifica focos de condensación. Leve derrame pleural derecho y laminar izquierdo. Grandes vasos mediastínicos permeables. Placas de ateroma parcialmente calcificadas parietales aórticas y en troncos supraaórticos. Leve dilatación del tronco arteria pulmonar hasta 32 mm. Corazón de tamaño conservado. Leve cantidad de líquido pericárdico. Linfonodos mediastínicos de tamaño normal. Sonda enteral avanzada a abdomen. Catéter epicutáneo derecho con extremo distal en aurícula derecha. No se observa lesiones óseas infiltrativas. Colección líquida, con algunas áreas de mayor densidad, de aspecto hemático y pequeñas burbujas de gas en las partes blandas de la región cervical inferior, lateralizada a derecha, que ejerce discreto efecto de masa sobre las estructuras vasculares adyacentes. Catéteres de drenaje en las partes blandas cervicales anteriores. Amplia comunicación entre la orofaringe y el plano cutáneo hacia la derecha, de paredes engrosadas, que también se encuentra comunicado a la colección antes descrita. Signos de daño hepático crónico asociado a pequeñas adenopatías del ligamento gastrohepático, esplenomegalia y moderada cantidad de líquido libre peritoneal.
Impresión: Colección de partes blandas cervical inferior derecha, con fístula faringo - cutánea, según lo descrito. Leve derrame pleural derecho y laminar izquierdo. Enfisema pulmonar. Ateromatosis aórtica. Leve dilatación de la arteria pulmonar. Signos de daño hepático crónico con hipertensión portal.